TC de tórax
Descripción de hallazgos: Árbol traqueo-bronquial principal permeable. Pequeño traqueocele posterolateral derecho. Engrosamiento difuso de las paredes bronquiales. Bronquiectasias varicosas y quísticas en LSD y LID, de leve mayor extensión. Múltiples opacidades parcheadas de distribución predominantemente periférica que comprometen todos los segmentos pulmonares, con mayor extensión en lóbulos inferiores, en su conjunto abarcan aproximadamente un 20-30% del parénquima pulmonar. Nódulos pulmonares descritos en LM sin cambios. Banda atelectásica en LID. Superficies pleurales y pericardio sin alteraciones. Cardiomegalia a expensas de la AI. Válvulas protésicas aórtica y mitral. Calcificaciones en plano valvular tricuspídeo. Grandes vasos mediastínicos de trayecto y calibre normales. Ateromatosis cálcica aórtica. Adenopatías hiliares bilaterales de hasta 11 mm. Pequeño nódulo tiroideo derecho de 3 mm. Pequeña hernia hiatal por deslizamiento. Esqueleto torácico sin lesiones de aspecto agresivo. Alambres de esternotomía continuos. Disminución de la densidad hepática con lesiones hipodensas bien delimitadas, la más grande de hasta 71 mm de leve mayor tamaño.
Impresión: Neumonía multifocal con patrón sugerente de COVID-19. Adenopatías hiliares, de aspecto reactivo. Bronquiectasias derechas de leve mayor extensión. Nódulos pulmonares derechos estables. Cardiomegalia de predominio auricular izquierdo. Ateromatosis aórtica. Hernia hiatal. Pequeño nódulo tiroideo derecho. Esteatosis y lesiones focales hepáticas, una de ellas de mayor tamaño.